Tomografía computada de tórax

Hallazgos:
Vía aérea principal permeable. No se observa focos de condensación ni nódulos pulmonares sospechosos. Tampoco hay evidencia de enfermedad pulmonar difusa. Nódulos pulmonares calcificados bilaterales, benignos. Bandas atelectásicas bibasales. Grandes vasos mediastínicos de calibre conservado. Calcificaciones parietales aórticas y en el origen de los troncos supraaórticos. Algunas placas calcificadas en la raíz aórtica pero no se observa compromiso cálcico de la aorta ascendente tubular. Corazón aumentado de tamaño, con crecimiento de la aurícula izquierda. Extensas calcificaciones en arterias coronarias. No se observa derrame pericárdico. Linfonodos mediastínicos de tamaño normal, varios calcificados. Pequeña hernia hiatal por deslizamiento. No se observa lesiones óseas infiltrativas. Dilatación de la vía biliar intra y extrahepática hasta 12 mm en el colédoco.

Impresión:
Ateromatosis aortocoronaria.